TC de tórax

Hallazgos:
Cambios postquirúrgicos caracterizados por clips quirúrgicos en mediastino anterior, edema y enfisema de partes blandas cervicotorácicas anteriores, leve hemopericardio y mínimo neumomediastino de leve menor cuantía que en examen previo. Tubos de drenaje subxifoideos pleurales en el tercio posterosuperior de ambos espacios pleurales y un tubo en el mediastino, sin cambios. Pequeña colección hemática en el mediastino anterior de leve mayor tamaño que en examen anterior, en la cuál persiste signos de sangrado activo. Actualmente mide 46 x 42 por 43 mm Aorta torácica y troncos supraaórticos permeables. Catéter yugular derecho con extremo distal en aurícula derecha, sin cambios. No se observan defectos de llene en el árbol arterial pulmonar compatibles con trombos. Tronco de la arteria pulmonar de 28 mm de diámetro. Cámaras cardiacas de tamaño conservado, con relación VD/VI < 1. No se observa tromos intracavitarios. Tubo traqueal con su extremo distal bajo, a 18 mm de la carina. Se ha agregado un foco de condensación en el LII. Atelectasias subsegmentarias bibasales de aspecto pasivo de leve mayor extensión. Leve engrosamiento septal liso pulmonar bilateral, mayor que en estudio previo. Aumento del derrame pleural en forma bilateral actualmente moderado, mayor a izquierda . Neumotórax laminar bilateral. No se observa linfonodos mediastínicos aumentados de tamaño. Alambres de cerclaje esternal sin signos de fractura. Electrodos epicárdicos. Hematoma en el espesor del músculo pectoral menor derecho, sin cambios.

Impresión:
Pequeño hematoma mediastínico anterior, con signos de sangrado venoso activo, de leve mayor tamaño que en estudio previo. Signos de edema pulmonar de leve mayor extensión. Condensación en el LII. Moderado derrame pleural bilateral, mayor a izquierda Hematoma del músculo pectoral menor derecho.